Informe de TC de tórax
Hallazgos: Árbol traqueo bronquial principal permeable. No observo focos de condensación. No se observan bulas. Neumotórax laminar izquierdo. No observo nódulos pulmonares de aspecto sospechoso. Mínimo derrame izquierdo. Corazón de tamaño normal. No observo derrame pericárdico. Vasos mediastínicos de trayecto y calibre conservado. No observo lesiones óseas traumáticas ni destructivas en el esqueleto torácico.
Impresión: Neumotórax laminar izquierdo.